Tomografía computada de tórax
Hallazgos: Árbol traqueo-bronquial principal permeable. Pulmones adecuadamente insuflados, con múltiples nódulos sólidos bilaterales de hasta 7mm. Superficies pleurales y pericardio sin alteraciones. Corazón de tamaño normal. Grandes vasos mediastínicos de trayecto y calibre normales. Múltiples adenopatías mediastínicas e hiliares bilaterales confluentes de hasta 41mm. Parénquima hepático reemplazado por incontables lesiones focales hipodensas de comportamiento hipovascular.. Severa dilatación de vía biliar intra y extrahepática. Vesícula biliar distendida, de pared engrosada, con bacinete incluído dentro de masa hiliar de bordes difusos. Páncreas y bazo de forma y tamaño normales. Nódulo hipovascular de 25mm en glándula suprarrenal izquierda. Riñones normosituados, de forma, tamaño y grosor del parénquima normales, con algunas imágenes hipodensas de hasta 8mm. No se observa hidronefrosis. Vejiga moderadamente distendida, de pared fina, con contenido homogéneo. Útero de tamaño normal. No se observan masas anexiales. Aorta y vena cava inferior permeables. Estómago distendido, de pared fina. Intestino delgado y colon de disposición y calibre normales. Moderada cantidad de líquido ascítico y múltiples comnglomerados de adenopatías retroperitoneales y mesentéricas.
Impresión diagnóstica: Masa infiltrante difusa en hilio hepático, que impresiona ser de origen vesicular. Múltiples lesiones focales pulmonares, hepáticas, mediastínicas, retroperitoneales y mesentéricas sugerentes de implantes secundarios